Tomografía computada de tórax

Hallazgos:
Adecuado contraste de la arteria pulmonar y ramas principales. Defecto de llene endoluminal central, compatible con trombo a nivel de rama interlobar y segmentarias para el lóbulo superior e inferior. Tronco arterial pulmonar de calibre normal, mide 20 mm. Cámaras cardíacas de tamaño conservado, con relación VD/VI menor de 1. No se observa derrame pericárdico. Aorta torácica permeable y de calibre conservado, con placas de ateroma parietales parcialmente calcificadas. Linfonodos mediastínicos de tamaño normal. Vía aérea principal permeable. Atelectasias lineales subsegmentarias en ambos lóbulos inferiores. Actualmente no se observa derrame pleural. No se observa neumotórax. No se observa nódulos pulmonares sospechosos. Leve enfisema pulmonar de predominio paraseptal. Esqueleto torácico sin lesiones destructivas.

Impresión diagnóstica:
Hallazgos compatibles con tromboembolismo pulmonar en ubicaciones descritas, sin signos de sobrecarga derecha. Atelectasias lineales bilaterales. Enfisema pulmonar. Ateromatosis aórtica.